TC DE TÓRAX
HALLAZGOS: Árbol traqueo-bronquial principal permeable. Alteración pulmonar difusa caracterizada por por retículo fino, vidrio esmerilado, y bronquiectasias por tracción de distribución tanto subpleural como peribroncovascular, sin gradiente apical basal significativo. Algunas imágenes cistoideas agrupadas configurando un foco pequeño de panalización en el lóbulo superior derecho. Con respecto a estudios previos disponibles la alteración pulmonar difusa no ha variado significativamente. Enfisema paraseptal leve, de predominio en lóbulos superiores. Nódulo subsólido de 3 mm en segmento apical del lóbulo superior derecho (imagen 65) Se observa 4 nódulos sólidos entre 3 y 5 mm en lóbulo superior derecho (imágenes 83, 85 y 87) Los nódulos descritos no han variado significativamente, y no se observa nuevo nódulos. No se observa derrame pleural ni pericárdico. Corazón de tamaño normal. Ateromatosis coronaria. Grandes vasos mediastínicos de trayecto normal. Aumento de calibre del tronco de la arteria pulmonar, mide 33 mm. Linfonodos mediastínicos e hiliares aumentados de tamaño, el mayor de 11 mm de diámetro menor en el grupo paratraqueal inferior derecho. Esqueleto torácico sin lesiones traumaticas ni infiltrativas.
IMPRESIÓN: Enfermedad pulmonar difusa fibrosante, de patrón no consistente con UIP, y que permanece estable con respecto al estudio previo. Enfisema pulmonar leve. Nódulos pulmonares de naturaleza indeterminada, estables. Ateromatosis coronaria.